Hallazgos: Vía aérea principal permeable. No se observa focos de condensación. Tampoco nódulos pulmonares de carácter sospechoso ni derrame pleural. El pequeño nódulo de 3 mm en el segmento basal posterior del lóbulo inferior izquierdo (imagen 214) no presenta cambios. Bandas atelectásicas basales derechas. Reservorio de quimioterapia subcutáneo pectoral derecho, con extremo de catéter en vena cava superior. Grandes vasos mediastínicos permeables y de calibre normal. Corazón de tamaño normal. Calcificaciones parietales aórticas. Pequeños nódulos hipodensos tiroideos. No se identificaron adenopatías. Hernia diafragmática posterior izquierda con contenido adiposo. Sin lesiones óseas de carácter destructivo. Cambios degenerativos en columna vertebral.
Impresión: Sin evidencias de diseminación torácica. Ateromatosis aórtica.